Tomografía computada de tórax

Hallazgos:
Examen técnicamente adecuado, con buena opacificación de la arteria pulmonar y sus ramas. No se observan defectos de llene en el árbol arterial pulmonar compatibles con trombos. Tronco de la arteria pulmonar de 25 mm de diámetro. Cámaras cardiacas de tamaño conservado, con relación VD/VI < 1. Grandes vasos mediastínicos sin alteraciones. No se observan linfonodos mediastínicos aumentados de tamaño. Superficies pleurales y pericardio sin alteraciones. Adenopatías paratraqueales inferiores derechas, subcarinales, hiliares izquierdas y paraesofágicas de hasta 10 mm, sin cambios significativos. Árbol traqueo-bronquial principal permeable. Han aumentado en extensión y densidad los múltiples focos de condensación y vidrio esmerilado, son de predominio periféricos, que comprometen todos los lóbulos, asociado a áreas de engrosamiento septal en morfología en empedrado y algunos signos de organización. Esqueleto torácico sin lesiones de aspecto agresivo.

Impresión:
Examen sin evidencias de tromboembolismo pulmonar. Neumonia multifocal con patrón típico para COVID, con mayor extensión y densidad que en estudio previo Adenopatias mediastínicas, probablemente reactivas.